TC de tórax
Descripción de hallazgos: Árbol traqueo-bronquial principal permeable. No se observan imágenes de condensación. Nódulo sólido de 3 mm en el segmento apical del lóbulo superior derecho (imagen 65), sin cambios respecto a estudio del 2016, benigno. Superficies pleurales y pericardio sin alteraciones. Corazón de tamaño normal. Grandes vasos mediastínicos de calibre y trayecto normales. Tronco de la arteria pulmonar de 29 mm de diámetro. No se observan linfonodos mediastínicos ni hiliares aumentados de tamaño. Esqueleto torácico sin lesiones destructivas evidentes. Pequeña hernia por deslizamiento. En segmento visible del abdomen se identifica una pequeña lesión hepática hiperdensa de 8 mm, no caracterizable completamente en este estudio aunque pudiera corresponder a un hemangioma.
Impresión diagnóstica: Estudio sin evidencia de recidiva de sarcoidosis. No se identifican adenopatías mediastínicas. Hernia hiatal.